TC DE TÓRAX
HALLAZGOS: Tráquea y bronquios fuentes permeables, con secreciones endoluminales, especialmente en los bronquios segmentarios de los lóbulos inferiores. Tubo endotraqueal con extremo a 5 cm de la carina. Persiste atelectasia de gran parte de los lóbulos inferiores. Derrame pleural bilateral, a derecha moderado, con algunos contornos convexos y a izquierda de menor cuantía que en exámenes previos. Cateter tipo pig tail en el aspecto posterolateral del espacio pleural izquierdo, alejado del lóbulo de mayor tamaño. No se observa neumotorax. Grandes vasos mediastínicos permeables, con placas de ateromas parietales aórticas. Corazón de tamaño conservado. Esófago con endoprótesis de lumen amplio, con extremo distal en estomago Sonda enteral con extremo infradiafragmático. Respecto a TC del 2 de octubre de 2013, se observa leve disminución de tamaño de la colección hidroaérea periesofágica inferior izquierda. Tubo de drenaje con extremo proximal el mediastino posterolateral izquierdo, dirigido hacia el abdomen. Linfonodos mediastínicos levemente aumentados de tamaño, sin cambios. Catéter venoso yugular izquierdo, con extremo en vena cava superior. Tiroides aumentada de tamaño, con algunas imágenes nodulares, la mayor de 20 mm a izquierda.
IMPRESIÓN: Colección hidroaérea periesofágica inferior izquierda de leve menor tamaño que en examen previo. Derrame pleural bilateral, con signos de loculación a derecha y de menor cuantía a izquierda. Atelectasia de los lóbulos inferiores. Linfonodos mediastínicos levemente aumentados de tamaño. Ateromatosis cálcica aórtica.